TC DE TÓRAX
DESCRIPCIÓN DE HALLAZGOS: En el parénquima se observan numerosos nódulos de distintos tamaños que siguen principalmente los bronquios y vasos centrales, son de estructura homogénea, de contornos bien delimitados con uso de contraste endovenoso y tienen densidad de hasta 60 UH. Estas lesiones se extienden hacia las regiones hiliares donde se observan adenopatías. En el mediastino se observa una masa adenopática en la región subaórtica de 29 x 35 mm. También se observan algunos nódulos en la cisura mayor y menor en ambos pulmones. Leve ascenso del hemidiafragma izquierdo. Leve derrame pleural izquierdo. Atelectasia pasiva en el lóbulo inferior izquierdo. Grandes vasos mediastínicos de trayecto conservado. Aumento de calibre del tronco de la arteria pulmonar, mide 34 mm. Corazón de tamaño normal. Pericardio sin alteraciones. En la región mamaria derecha se observa de 6,5 x 3,4 cm, levemente heterogénea, cuyos contornos se confunden con el plano cutáneo y los planos profundos. No hay evidente invasión costal. Osteopenia. Lesiones óseas destructivas con aumento de partes blandas asociado compatibles con implantes secundarios en columna dorsal. Fractura por aplastamiento T12. Lesiones líticas costales con fracturas en el lado izquierdo.
IMPRESIÓN: Masa sólida mamaria derecha de aspecto neoplásico. Nódulos pulmonares y pleurales bilaterales compatibles con implantes secundarios. Adenopatías mediastínicas. Implantes óseos secundarios. Leve derrame pleural izquierdo. Ateroesclerosis aórtica y coronaria.